TC de tórax
Hallazgos: Numerosos nodulos pulmonares bilaterales, no mayores de 6 mm de diámetro, cuatro en el lóbulo superior derecho, uno en el lóbulo inferior derecho, cuatro en el lóbulo superior izquierdo, siete en el lóbulo inferior izquierdo. No se observa linfonodos mediastínicos aumentados de tamaño. Cámaras cardíacas de tamaño normal. Placas ateromatosas calcificadas en aorta. Raíz aórtica de calibre normal. Aorta ascendente de calibre normal (3.3 cm). Dilatación de la aorta descendente proximal, alcanzando un diámetro de aproximadamente 3.7 cm.
Impresión diagnóstica: Nódulos pulmonares bilaterales, compatibles con metastasis. Ateromatosis cálcica aórtica.